INFORME DE TC DE TÓRAX

HALLAZGOS:
Vía aérea principal permeable. Secuela actínica en lóbulo superior derecho y lóbulo medio. Densidades lineales en el lóbulo inferior derecho de aspecto residual. Pequeños nódulos paracisurales izquierdos menores de 4 mm, sin cambios. No se observa derrame pleural ni neumotórax. Leve engrosamiento pleural basal derecho que impresiona de origen residual, sin cambios. Grandes vasos de trayecto y calibre conservados. Corazón de tamaño normal. Linfonodos mediastínicos menores de 10 mm. Esófago dilatado, con contenido líquido-aéreo. Engrosamiento cutáneo mamario derecho, con imagen de partes blandas axilar ipsilateral sin variaciones. Pequeñas hernias diafragmáticas posteriores con contenido adiposo.

IMPRESIÓN:
Secuelas postactínicas en lóbulo superior derecho y lóbulo medio. Dilatación esofágica.